Informe de TC de tórax
Hallazgos: Árbol traqueo-bronquial principal permeable, de paredes levemente engrosadas. Enfisema moderado , de distribución preferente paraseptal en lóbulos superiores y segmento apical del LID, con algunas bulas subpleurales bilaterales. Área de consolidación subpleural en ambos vértices pulmonares, asociada a bronquiectasias por tracción, posiblemente focos de neumonía organizada.. Nódulos sólidos bilaterales, de morfología triangular y que miden hasta 5 mm (imágenes 31, 36, 76, 79, 80, 87, 115). Superficies pleurales y pericardio sin alteraciones. No se evidencia derrame pleural. Corazón de tamaño normal. Grandes vasos mediastínicos de trayecto y calibre normales. No se observa adenopatías mediastínicas. Esqueleto torácico sin lesiones traumáticas ni infiltrativas evidentes.
Impresión: Enfisema pulmonar, bullas subpleurales y pequeñas áreas de consolidación subpleural retráctil en ambos vértices. Nódulos bilaterales, con aspecto de linfonodos intrapulmonares.